TC de tórax

Descripción de hallazgos:
Examen técnicamente adecuado, con contraste óptimo a nivel de arteria pulmonar y ramas segmentarias. Se observa un trombo en arteria segmentaria basal posterior derecha a la altura de su bifurcación Arteria pulmonar mide 22 mm a 3 cms de la bifurcación. Aorta ascendente mide 25 mm. Cámaras cardiacas de tamaño normal. No se observa desviación de septal. Relación VD/VI menor a 1. Árbol tráqueo-bronquial principal permeable. Pulmones sin imágenes de condensación ni nódulos. No se observa derrame pleural ni neumotórax. No se observa linfonodos mediastínicos aumentados de tamaño.

Impresión:
Compatible con TEP segmentario, sin signos de sobrecarga ventricular derecha.